Hallazgos:
Árbol tráqueo-bronquial principal permeable. Discreto aumento de grosor de las paredes bronquiales. Tenues densidades centrolobulillares bilaterales mal definidas. No se observan imágenes de condensación ni nódulos. Finas bandas atelectásicas en lóbulo medio y língula. No se aprecia derrame pleural. Superficies pleurales y pericardio sin alteraciones. Grandes vasos mediastínicos de trayecto y calibre normal. Placas ateromatosas mixtas predominantemente hipodensas en el arco aórtico y aorta descendente. Corazón de tamaño normal. No se observa linfonodos mediastínicos ni hiliares aumentados de tamaño. No se observan óseas traumáticas ni destructivas.

Impresión:
Sin evidencia de diseminación intratorácica de su enfermedad de base. Enfermedad ateromatosa aórtica. Signos de enfermedad de la vía aérea ( aumento de grosor parietal y tenues densidades centrolobulillares sugerente de bronquiolitis respiratoria).